Antecedentes clínicos de lupus. Artritis reumatoide. Obs enfermedad pulmonar difusa. Hallazgos. Tráquea y bronquios de calibre normal, permeable. Bandas atelectásicas subsegmentarias en segmentos ambos lóbulos inferiores, de predominio izquierdo y en língula. Algunos quistes pulmonares bilaterales de hasta 10 mm Leve engrosamiento pleuroparenquimatoso en ambos lóbulos superiores, inespecífico. No se observan signos de una enfermedad pulmonar intersticial. Superficies pleurales normales. Corazón de tamaño normal. Aorta torácica y arteria pulmonar de calibre conservado. No se identifican adenopatías. Linfonodos axilares izquierdos de mayor tamaño que lo habitual. No se observan lesiones óseas destructivas. Disminución difusa del coeficiente de atenuación hepático compatible con esteatosis.

Impresión:
Discreto engrosamiento pleuroparenquimatoso inespecífico en ambos lóbulos superiores. Bandas atelectásicas subsegmentarias basales. Ganglios axilares izquierdos levemente aumentados de tamaño.